Informe de TC de tórax

Descripción de hallazgos:
Árbol traqueo bronquial principal permeable. Cambios quirúrgicos en el cervicales y secuelas actínicas de los ápices pulmonares hacía anterior, sin cambios. Atelectasia discoidea del segmento basal lateral derecho, menos destacadas en el estudio anterior. Algunas bandas atelectásicas subsegmentarias en el lóbulo inferior izquierdo. Foco de condensación en la región inferior y medial del lóbulo medio, con pequeños nódulos peribronquiales, periféricos. No se observa ocupación bronquial o nódulos a este nivel. No se observan nódulos pulmonares de carácter sospechoso. Algunos cambios fibróticos del parénquima pulmonar paramediastínico superior derecho. Superficies pleurales y pericardio sin alteraciones. Corazón de tamaño conservado. Grandes vasos mediastínicos de trayecto y calibre conservados. No se observa linfonodos mediastínicos aumentados de tamaño. Esqueleto torácico sin lesiones traumáticas ni infiltrativas evidentes. Catéter de quimioterapia con reservorio proyectado en la región supraclavicular derecha, catéter con extremo distal proyectado en vena cava superior.

Impresión:
Pequeño foco de condensación del lóbulo medio que no estaba presente en el estudio previo. Bandas atelectásicas basales bilaterales. Se sugiere control